Informe de TC de tórax

Hallazgos:
Árbol tráqueo-bronquial principal permeable. Grandes vasos mediastínicos de trayecto y calibre normal. El tronco de la arteria pulmonar mide 30 mm. Pulmones bien insuflados, sin imágenes de condensación. Opacidades reticulares finas asociadas a bronquiolectasias por tracción, de distribución periférica. No se observan cambios significativos en relación a TC del 20 de julio de 2012. La lesión nodular del lóbulo inferior derecho detectada en examen previo ha desaparecido. No se observa derrame pleural ni neumotórax. No se observa linfonodos mediastínicos aumentados de tamaño. Corazón de tamaño normal. Derrame pericárdico de moderada cuantía, sin cambios.

Impresión diagnóstica:
Signos de enfermedad pulmonar difusa secundaria a enfermedad del colágeno, posiblemente NSIP fibrosa. Derrame pericardico